Tomografía computada de tórax
Hallazgos: Válvula aórtica bicúspide de velos finos no calcificados con apertura sistólica conservada. Los diámetros de la raíz aórtica son: Anillo 31 Senos 44 Unión seno tubular 39 Dilatación de la aorta ascendente tubular, que alcanza 55 mm de diámetro (área de 1400 mm2) lo que representa crecimiento con respecto a estudio previo, en que este diámetro era de aproximadamente 49 mm. El arco aórtico proximal tiene diámetro de 36 mm, arco trasverso 29 mm, y arco distal 25 mm. Aorta descendente torácica de calibre normal , 24 mm. Troncos supraaórticos con secuencia de origen convencional, sin alteraciones. Corazón de tamaño conservado. Arteria pulmonar de calibre normal. No hay alteración de la pleura, ni el pericardio. Vía aérea central permeable, pulmones insuflados, sin imagen de condensación ni nódulos.
Impresión: Dilatación de la raíz aórtica con diámetro máximo 44 mm. Dilatación de la aorta ascendente con diámetro máximo 55 mm. Válvula aórtica bicúspide.